Tomografía computada de tórax
Hallazgos: Árbol tráqueo-bronquial principal permeable. Grandes vasos mediastínicos de trayecto y calibre normal. Pulmones bien insuflados, sin imágenes de condensación. Pequeños nódulos calcificados menores de 5 mm en segmento superior del lóbulo inferior derecho. Nodulo solido periferico de 3 mm en el segmento basal posterior del LII. No se observa derrame pleural. No se observa linfonodos mediastínicos aumentados de tamaño. Corazón de tamaño normal.
Impresión: Examen sin hallazgos sugerentes de TBC. Pequeño nodulo de naturaleza indeterminada en el lóbulo inferior izquierdo.